TOMOGRAFÍA COMPUTADA DE TÓRAX
HALLAZGOS: Asimetría pulmonar, con pulmón derecho marcadamente disminuido de volumen. Engrosamiento bronquial, de similar cuantía con respecto estudio previo La masa en el ápice del lóbulo superior derecho visible en examen previo, actualmente no es posible caracterizar debido a cambios de la arquitectura pulmonar determinados por engrosamiento peribroncovascular y focos de condensación en esta zona. Han aparecido al menos tres nódulos pulmonares, el mayor de ellos mide 10 mm en el segmento basal lateral del lóbulo inferior derecho (imagen 168), los otros dos miden 7 y 5 mm, se encuentran ubicados en lóbulo inferior derecho y ápico posterior respectivamente (imagen 181 y 96). Ha aumentado el engrosamiento y focos de condensación peribroncovasculares con aparición también de focos periféricos, que actualmente comprometen todo los lóbulos pulmonares derechos, en particular las regiones medias y superiores, y en reemplazado en las áreas de vidrio esmerilado visibles en examen previo. Los cambios fibróticos caracterizados, sin variación significativa. Se han resuelto los focos de vidrio esmerilado en el lóbulo superior izquierdo. No se identifica derrame pleural. Posible engrosamiento pleural. Grandes vasos mediastínicos de calibre normal. Calcificaciones parietales en aorta, vasos supraaórticos y coronarias. Corazón de tamaño normal. No se observa derrame pericárdico. Adenopatía paratraqueal inferior derecha, sin cambios. Han aumentado de tamaño de los ganglios subcarinales, medía hasta 9 mm y actualmente mide hasta 17 mm. No se observa lesiones óseas de aspecto agresivo.
IMPRESIÓN: Aparición de nódulos pulmonares sólidos bilaterales sugerentes de implantes secundarios. Adenopatías mediastínicas, con aumento de tamaño de las adenopatías subcarinales con respecto al estudio previo. Pulmón derecho disminuido de volumen, asociado focos de condensación peribroncovascular y periférico, con posible engrosamiento pleural que impresiona en contexto de cambios actínicos. Resto examen sin cambios significativos.